Informe de TC de tórax

Hallazgos:
Adecuado contraste de la arteria pulmonar y sus ramas. No se observa defectos de llene en sugerentes de trombos. El tronco de la arteria pulmonar mide 28 mm. Corazón de tamaño conservado. No se observa derrame pericárdico. Aorta torácica permeable, de calibre normal, con algunas calcificaciones parietales. Calcificaciones coronarias. Sin cambios las finas imágenes lineales hiperdensas en el lumen de la vena yugular interna derecha. No se observa adenopatías ni derrame pleural. Persiste área sin pared delimitable con densidad hemática mediastínica prevascular izquierda, adyacente al arco aórtico, de leve menor tamaño, mide 38 x 22 mm en el plano axial versus 42 x 26 mm en el examen previo, ha reaparecido el plano adiposo adyacente al arco, tiene una mínima extensión rodeando el origen de los troncos supraaórticos. No se observa neumomediastino. Vía aérea principal permeable. Traqueostomía, bien posicionada. No se observa focos de condensación ni nódulos de morfología sospechosa. Esqueleto torácico sin lesiones de carácter agresivo. Sonda enteral avanzada a abdomen. Catéter epicutáneo izquierdo con extremo distal en vena innominada y catéter yugular izquierdo con extremo en vena cava superior.

Impresión:
Sin evidencias de tromboembolismo pulmonar. Disminución de tamaño de la colección hemática mediastínica izquierda. Ateromatosis aortocoronaria.